DESCRIPCIÓN DE HALLAZGOS: Tubo endotraqueal con su extremo distal insinuado en bronquio fuente derecho. Pulmones hipoinsuflados. Condensación, con perdida de volumen pulmonar, que compromete ambos lóbulos inferiores. Engrosamiento de los planos cisurales. No se observa derrame pleural. Grandes vasos mediastínicos de trayecto y calibre normal. Calcificaciones parietales en arco aortico. No se observa linfonodos mediastínicos aumentados de tamaño. Corazón aumentado de tamaño sin signos de derrame pericardico.
IMPRESIÓN: Condensación pulmonar bibasal. Cardiomegalia. Ateromatosis calcica aortica.